TC de tórax

Hallazgos:
Arteria pulmonar permeable, adecuadamente contrastada. Aumento de calibre del tronco de la arteria pulmonar (33 mm) y de ramas intrapulmonares. No se observan defectos de llene sugerentes de tromboembolismo pulmonar. Aorta de calibre normal. Como variante anatómica se observa vena cava superior persistente que drena al seno coronario. Aumento de tamaño cardíaco. Marcapasos bicameral con electrodos en aurícula y ventrículo derechos. Puentes coronarios. Derrame pericárdico laminar. No se observan adenopatías hiliares mediastínicas. Tráquea y bronquios principales permeables. Extenso derrame pleural izquierdo y moderado a derecha, asociado a atelectasia completa del lóbulo inferior izquierdo y atelectasias subsegmentarias basales derechas.

Impresión diagnóstica:
Examen sin signos de tromboembolismo pulmonar. Extenso derrame pleural izquierdo y moderado a derecha, asociado a atelectasia lobar inferior izquierda y subsegmentarias basales derechas. Cardiomegalia. Signos de hipertensión pulmonar.